Informe de TC de tórax

Hallazgos:
Masa central en el lóbulo superior derecho, amputando el bronquio lobar y el tronco anterior de la rama derecha de la arteria pulmonar. Dicha lesión se confunde con una masa confluente de adenopatías paratraqueales superiores e inferiores derechas y subcarinales. También se observa algunas adenopatías en mediastino contralateral e hiliares contralaterales, las que alcanzan diámetros de hasta 19 mm. El conglomerado de adenopatías comprime parcialmente la vena cava superior. En ambos pulmones se observa numerosos nódulos de distintos tamaños de distribución central y periférica. El mayor alcanza aproximadamente 9 mm y se ubica en el segmento apical del lóbulo superior derecho. En el parénquima pulmonar del lóbulo superior derecho distal a la masa se observa zonas de atenuación en vidrio esmerilado y septos engrosados, posiblemente en relación a linfangitis carcinomatosa o ingurgitación linfática por bloqueo central. Cámaras cardíacas de tamaño normal. No observo derrame pleural. No observo derrame pericárdico.

Impresión:
Imagen compatible con Ca pulmonar primario con metástasis mediastínicas y pulmonares.